Tomografía computada de tórax
Hallazgos: Cáncer de colon operado el 13 agosto, etapificación. No se cuenta con exámenes previos. Hallazgos. Vía aérea principal permeable. Engrosamiento bronquial y algunas bronquiectasias cilíndricas bibasales. Secreciones traqueales. No se observa focos de condensación ni nódulos pulmonares. Bandas atelectásicas bibasales. Líquido pleural laminar bilateral. No se observa neumotórax. Grandes vasos mediastínicos permeables y de calibre normal. Mínima calcificación de la pared aórtica. Corazón de tamaño normal. No se observaron adenopatías. Sonda enteral avanzada a abdomen. Sin lesiones óseas de carácter destructivo. Mínimo neumoperitoneo, en contexto postquirúrgico.
Impresión diagnóstica: Sin evidencia de diseminación torácica.